TC de tórax

Hallazgos:
Árbol traqueo-bronquial principal permeable. Atelectasia en el lóbulo inferior izquierdo asociado a leve derrame pleural ipsilateral. Atelectasia segmentaria en el lóbulo inferior derecho. Opacidad focal en vidrio esmerilado de ubicación subpleural en el segmento anterior del lóbulo superior izquierdo. Corazón de tamaño normal. Pericardio sin alteraciones. Grandes vasos mediastínicos de trayecto y calibre normales. Ateromatosis aórtica. No se observan linfonodos mediastínicos aumentados de tamaño. Esqueleto torácico sin lesiones traumáticas ni infiltrativas evidentes. Cambios degenertaivos de la columna dorsal. Aumento de volumen del lóbulo tiroideo izquierdo a expensas de un nódulo heterogéneo de 19 mm de diámetro mayor. Sonda enteral con extremo distal infradiafragmático. Vía venosa central derecha con extremo distan el vena cava superior.

Impresión:
Atelectasias bibasales, asociado a leve derrame pleural izquierdo. Pequeños focos de vidrio esmerilado, inespecífico, posiblemente inflamatorio. Nódulo tiroideo izquierdo.